INFORME DE TC DE TÓRAX
DESCRIPCIÓN DE HALLAZGOS: Tráquea y bronquios principales permeables. Estructuras vasculares mediastínicas de calibre normal. Ateromatosis calcificada leve en el arco aórtico, aorta descendente y vasos supraaórticos. No se observa linfonodos mediastínicos aumentados de tamaño. Cardiomegalia moderada. Calcificaciones en arterias coronarias. Pericardio fino. Atelectasia paracisural en el segmento lingular, con convergencia y leve incurvación de estructuras vasculares en relación a ella. Extenso derrame pleural izquierdo, con atelectasia pasiva de los segmentos basales del lóbulo inferior izquierdo.. Fenómenos de fibrosis cortical en el segmento basal medial del lóbulo inferior derecho en relación a gruesos osteofitos vertebrales dorsales. Pequeño foco de fibrosis cortical inespecífico en el segmento lateral del lóbulo medio y engrosamiento septal escaso en segmento basal de lóbulo inferior derecho.. Nódulo sólido 4 m diámetro en el lóbulo superior derecho (imagen 71).
IMPRESIÓN: Extenso derrame pleural izquierdo con atelectasia pasiva casi global del lóbulo inferior ipsilateral. Ateromatosis aórtica y coronaria. Cardiomegalia. Atelectasia subsegmentaria lingular paracisural con inclusión estructuras vasculares ¿atelectasia redonda?. Pequeño nódulo pulmonar de naturaleza indeterminada.